Hallazgos:
Árbol Traqueo-bronquial principal permeable. No se observan imágenes de condensación ni nódulos pulmonares mayores 4 mm. Atelectasias en banda en ambos lóbulos inferiores. Mínimo derrame pericárdico. VI de tamaño normal, con un volumen de fin de diástole de 117 ml/m², volumen de fin de sístole 36 ml/m², fracción de eyección de 69%, la masa del miocardio de 152 g/m². Aurícula izquierda de 37 cm². Válvula mitral de velos engrosados, redundantes, acentuado prolapso de velo posterior especialmente en P3. Varias imágenes nodulares por la cara ventricular del velo posterior (P2 y P3), de menos de 5 mm, que no se logra determinar si corresponden a restos de cuerdas rotas o vegetación. Válvula aórtica tricuspídea, con calcificaciones. Extensas calcificaciones en vasos coronarios. Grandes vasos mediastínicos de calibre conservado. Placas ateromatosas calcificadas en aorta y de vasos supraaórticos. No se observan linfonodos mediastínicos mayores de 10 mm. Fractura antigua del 10º arco costal posterior izquierdo, con signos de consolidación. Dispositivo de marcapasos en región pectoral izquierda, con electrodos continuos y extremos distales en aurícula y ventrículo derechos.

Impresión:
No se demostró imagen de embolia séptica pulmonar. Engrosamiento valvular mitral, con imágenes hipodensas en relación al velo posterior que puede estar contexto de diagnóstico de referencia. Esclerosis cálcica aórtica. Moderada dilatación de aurícula izquierda. Ateromatosis aortocoronaria y de vasos supraaórticos.